Antecedentes clínicos de Ca testicular en control. Se dispone de tomografía computada previa del 13 de octubre del 2018 para comparar. Hallazgos. Tráquea y bronquios de calibre normal, permeables. No se han agregado nódulos pulmonares ni áreas de condensación. Persiste nódulo de 3 mm en lóbulo medio (imagen 186) que impresiona corresponder a linfonodo intrapulmonar, sin cambios. No se observa derrame pleural. Corazón de tamaño normal. Arteria pulmonar de 28 mm. Aorta de calibre y trayecto normales. Troncos vasculares supraaórticos de calibres normales. No se identifican adenopatías en mediastino. No se han agregado lesiones óseas.

Impresión:
Pequeño nódulo en lóbulo medio, estable. No hay variaciones significativas respecto del control previo.